Tomografía computada de tórax
Descripción de hallazgos: Árbol tráqueo-bronquial principal permeable. Grandes vasos mediastínicos de trayecto y calibre normal. Arteria pulmonar mide 27 mm de diámetro. Pulmones bien insuflados, sin imágenes de condensación ni nódulos. Pequeños focos de enfisema paraseptal en segmento apical del lóbulo superior derecho. Masas de densidad grasa, en ambos espacios subpleurales basales con interdigitación hacia el diafragma de 36 mm a derecha y 39 mm a izquierda, de diámetro mayor. No se observa derrame pleural. No se observa linfonodos mediastínicos aumentados de tamaño. Corazón de tamaño normal.
Impresión: Pequeñas hernias de Bordalech no complicadas. Mínimo enfisema.